Informe de TC de tórax
Antecedentes clínico neumonía del lóbulo superior derecho. Obs vasculitis Wegener ANCA (+). Se dispone tomografía computada previa del 21 de febrero del 2019 para comparar. Hallazgos. Tráquea y bronquios de calibre normal, permeables. Se han resuelto las opacidades de relleno alveolar en el lóbulo superior derecho y persiste un vidrio esmerilado en esta misma zona. No han aparecido otros focos de condensación o nódulos. No hay evidencia derrame pleural. Corazón de tamaño normal. Arteria pulmonar de calibre observado. Aorta de calibre y trayecto normales supraaórticos calibres conservados. No se han agregado adenopatías en mediastino. No se identifican lesiones óseas. Esteatosis hepática difusa.
Impresión: Resolución del foco condensante del lóbulo superior derecho. Persiste área de vidrio esmerilado en la actualidad. Resto sin cambios.